Descripción de hallazgos:
Vía aérea prinicipal permeable. No se observa imágenes de condensación. Enfisema paraseptal en los lóbulos superiores. Nódulos pulmonares de 2 y 4 mm en el segmento apical del lóbulo superior derecho, sin cambios de tamaño respecto a estudios previos. No se observa derrame pleural ni neumotórax. Grandes vasos mediastínicos de trayecto y calibre conservados. Corazón de tamaño normal. Linfonodos mediastínicos menores de 10 mm.

Impresión:
Pequeños nódulos pulmonares derechos de naturaleza indeterminada sin variaciones de tamaño respecto a exámenes previos. Enfisema pulmonar.